INFORME DE TC DE TÓRAX
ANTECEDENTES CLÍNICOS: Control infiltrados pulmonares bilaterales. Inmunosupresión. Esclerodermia. Se compara con tomografía del 18 de noviembre de 2019.
HALLAZGOS: Vía aérea permeable. Ha disminuido los focos de condensación y vidrio esmerilado bilaterales. Persisten algunas opacidades en vidrio esmerilado peribronquiales, particularmente en el pulmón izquierdo. Se ha resuelto el derrame pleural bilateral. No se observan nódulos mayores de 5 mm. Superficies pleurales normales. Aorta y arteria pulmonar de calibre conservado. Corazón de tamaño normal. Leve derrame pericárdico. Linfonodos hiliares y mediastínicos de tamaño normal. Dilatación esofágica. Estructura ósea sin lesiones destructivas o infiltrativas.
IMPRESIÓN: Disminución de las opacidades pulmonares bilaterales Resolución del derrame pleural bilateral.